Descripción de hallazgos: Árbol traqueo-bronquial principal permeable. No se observa focos de condensación ni nódulos sospechosos. Atelectasias subsegmentarias en los lóbulos inferiores. Leve derrame pleural izquierdo. Corazón de tamaño normal. No se observa derrame pericárdico. Grandes vasos mediastínicos de calibre normales. Arteria subclavia derecha aberrante. Pequeñas placas cálcicas en la raíz aórtica y troncos supraaórticos. No se observan adenopatías mediastínicas. Fracturas costales izquierdas desde la 4° a la 10°, con cabalgamiento de los arcos laterales de la 4°, 5° y 6° costillas.
Impresión: Fracturas costales izquierdas, algunas de ellas desplazadas. Leve derrame pleural izquierdo.